Descripción de hallazgos: En el parénquima no se observan nódulos ni focos de condensación. En los lóbulos superiores se aprecian algunas imágenes lineales periféricas subpleurales. Secreciones en bronquio principal izquierdo que se movilizan en control posterior. Superficies pleurales sin alteración. En el mediastino los grandes vasos tienen configuración y calibre normal. Ateromatosis aórtica. Ateromatosis de arterias coronarias. Corazón de tamaño normal. No se observan linfonodos hiliares o mediastínicos aumentados de tamaño. Linfonodos mediastínicos calcificados.
Impresión diagnóstica: Signos de leve enfermedad intersticial de predominio en los lóbulos superiores.